Informe de TC de tórax
Descripción de hallazgos: Derrame pleural derecho con varios lóculos, el mayor de ellos en el tercio medio del hemitórax en situación paramediastínica anterior (responsable de la opacidad visible en radiografía de tórax. También se observa un lóculo de menor tamaño en situación paravertebral derecha y otros basales postero-laterales en el seno costofrénico posterior. Con administración de medio de contraste se observa engrosamiento y realce de las hojas pleurales. Linfonodos aumentados de tamaño en situación para-traqueal derecha, de aproximadamente 16 mm. de diámetro. También se observa algunos linfonodos hiliares derechos discretamente aumentados de tamaño. Pequeño foco de condensación paracisural en el lóbulo medio. El pulmón izquierdo no presenta alteraciones. Salvo un pequeño foco de condensación periférico en el segmento basal antero-medial. Estructuras vasculares mediastínicas sin alteraciones. Corazón de tamaño normal. Adenopatía paracardíaca derecha de aproximadamente 11 mm. de diámetro. Nódulos en la glándula suprarrenal derecha de 2.7 cm. de diámetro y nódulo de 2.1 cm. de la glándula suprarrenal izquierda.
Impresión diagnóstica: Derrame pleural encapsulado a derecha. El engrosamiento y realce de las hojas pleurales sugieren que este se trata de un exudado. Adenopatías paratraqueales y paracardíacas. Nódulos suprarrenales.